Descripción de hallazgos:
Árbol traqueo-bronquial principal permeable. No se identifica focos de condensación ni nódulos pulmonares. Corazón de tamaño normal. Grandes vasos mediastínicos de tamaño y trayecto normales. Superficies pleurales y pericárdica normales, sin derrame. Pequeñas adherencias pleurales basales izquierdas. No se observa linfonodos mayores de 10 mm de diámetro. Espondilosis dorsal, resto del esqueleto torácico sin lesiones

Impresión:
Examen sin signos de diseminación en tórax de primario conocido.